Tomografía computada de tórax
Descripción de hallazgos: Árbol traqueo-bronquial principal permeable. Pulmones sin imágenes de condensación. En el segmento superior del lóbulo inferior derecho se observa un a tenue opacidad alargada en vidrio esmerilado de 7 mm (imagen 65), inespecífica. No se observa nódulos pulmonares sospechosos. Superficies pleurales y pericardio sin alteraciones. Corazón de tamaño normal. Grandes vasos mediastínicos de trayecto y calibre normales. El tronco de la arteria pulmonar mide 23mm No se observan linfonodos mediastínicos aumentados de tamaño. Esqueleto torácico sin lesiones óseas destructivas.
Impresión diagnóstica: Examen sin hallazgos significativos.